HALLAZGOS:
Adecuada opacificación de arteria pulmonar y sus ramas. No se identifican defectos de llene sugerentes de trombos. Adecuado calibre de arteria pulmonar, mide 2,3 cm. Corazón levemente aumentado de tamaño. No hay derrame pericardico. Relación VD/VI menor a 1. Linfonodos hiliares, algo aumentados de tamaño, con calcificaiones, bilaterales. Traquea y bronquios principales permeables. Campos pulmonares bien expandidos. Se observa opacidades apicales bilaterales de aspecto secuelar. Banda atelectásica basal derecha. No se observa derrame pleural. Incidentalmente se observa dos lesiones hepáticas, hipodensas, redondeadas, con densidad líquida, de 1,5 cm y 1 cm a nivel de los segmentos segmento VIII y V respectivamente.

IMPRESIÓN DIAGNÓSTICA:
Examen negativo para tromboembolismo pulmonar. Opacidades apicales bilaterales de aspecto secuelar. Banda atelectásica basal derecha. Linfoadenopat{ias hiliares, bilaterales. Quistes hepáticos de aspecto simple.